Tomografía computada de tórax
Descripción de hallazgos: Árbol traqueo-bronquial principal permeable. Traqueostomía bien situada. Persiste sin cambios atelectasia de los segmentos basales del lóbulo inferior izquierdo, con bronquios permeables. Atelectasia pasiva basal derecha. No se observa condensaciones. Se ha introducido un tubo de drenaje pleural izquierdo con transcurso anterolateral y extremo en ápice, con contenido hidroaéreo en su extremo distal. Ha aparecido mínimo neumotórax izquierdo, y persiste leve derrame pleural izquierdo. No se visualiza el derrame pleural derecho. Corazón de tamaño normal. No se identifica derrame pericárdico. Grandes vasos mediastínicos de trayecto y calibre normales. Se ha retirado el catéter central periférico izquierdo. Se ha instalado un catéter central subclavio izquierdo con extremo en vena cava superior. El catéter central periférico derecho con extremo en vena cava superior. No se observan linfonodos mediastínicos ni axilares aumentados de tamaño. Sonda enteral avanzada a abdomen. Esqueleto torácico sin lesiones infiltrativas ni traumáticas. Enfisema leve de partes blandas en hemitórax izquierdo. Nódulo tiroideo izquierdo, sin cambios.
Impresión diagnóstica: Leve hidroneumotórax izquierdo, con tubo de drenaje proyectado al ápice en su aspecto anterolateral. Resolución del derrame pleural derecho. Atelectasias bibasales, mayor a izquierda. Resto del estudio sin cambios significativos.